Tomografía computada de tórax

Hallazgos:
Arbol traqueobronquial principal permeable. Pulmones adecuadamente insuflados, sin imágenes de condensación. Nódulo de 3 mm en el segmento anterior del LSD. Nódulo de 4 mm en el segmento basal posterior del LID. Nódulo subpleural de 6 mm en el segmento superior del LII. Nódulo de 5 mm en el segmento basal lateral del LII. Sin evidencia de enfermedad pulmonar insterticial. Superficies pleurales sin alteraciones. Corazón de tamaño normal. Pericardio sin alteraciones. Grandes vasos mediastínicos de trayecto y calibre conservados. No se identifican linfonodos mediastínicos aumentados de tamaño. Esqueleto torácico sin alteraciones.

Impresión:
Nódulos pulmonares bilaterales de naturaleza indeterminada.